Informe de TC de tórax
Antecedentes clínicos: Encefalitis autoinmune, búsqueda de neoplasia.
Descripción de hallazgos: Examen limitado por artefacto de movimiento respiratorio y adquisición en espiración. Vía aérea principal permeable. No se observa focos de condensación ni nódulos sospechosos. Atelectasia de gran parte del lóbulo inferior derecho y atelectasias subsegmentarias basales izquierdas. Derrame pleural laminar bilateral mayor a derecha. No se observa neumotórax. Grandes vasos mediastínicos permeables. Corazón de tamaño normal, sin derrame pericárdico. No se observa adenopatías mediastínicas. Sonda enteral avanzada a estómago. Pequeños nódulos hipodensos tiroideos bilaterales. Esqueleto torácico sin lesiones destructivas.
Impresión diagnóstica: Atelectasia del lóbulo inferior derecho. Derrame pleural laminar. Pequeños nódulos tiroideos.